TC de tórax

Descripción de hallazgos:
Leve artefacto por movimiento respiratorio. Buena opacificación de la arteria pulmonar y sus ramas. No se observa defectos de llene compatibles con trombos. Tronco de la arteria pulmonar de 26 mm de diámetro. Aumento de tamaño de las cámaras cardíacas derechas, con relación del VD/VI mayor a 1. Dilatación de vena cava inferior y venas suprahepáticas. Restantes vasos mediastínicos de calibre y trayecto conservado. Ateromatosis parcialmente calcificada aórtica. Finas calcificaciones en los velos de la válvula aórtica. No se observa linfonodos mediastínicos aumentados de tamaño. Leve derrame pleural bilateral. Tubo traqueal bien posicionado. Bronquios principales permeables. Atelectasias de segmentos basales posteriores en forma bilateral. No se observa focos de condensación ni nódulos mayores de 4 mm. Atelectasia parcial del lóbulo medio. Catéter venoso central derecho con su extremo distal insinuado en la aurícula derecha. No se observa lesiones traumáticas ni destructivas evidentes.

Impresión diagnóstica:
Sin evidencias de tromboembolismo pulmonar. Signos de sobrecarga de cámaras cardíacas derechas. Leve derrame pleural bilateral. Ateromatosis aórtica. Atelectasias bibasales y del lóbulo medio.